TOMOGRAFÍA COMPUTADA DE TÓRAX
DESCRIPCIÓN DE HALLAZGOS: Árbol traqueo bronquial principal permeable. Aumento del diámetro antero posterior de la tráquea. Enfisema pulmonar severo de distribución preferente centrolobulillar y en lóbulos superiores, confluyendo en bulas, la de mayor tamaño corresponde a una bula de 4.5 cm del segmento anterior del lóbulo superior derecho. No observo signos de fibrosis pulmonar. Nódulo no calcificado de 4 mm en segmento lateral del lóbulo medio. Voluminosa hernia hiatal. La aorta torácica presenta moderada calcificación de arco y porción ascendente y dilatación de la porción descendente, que alcanza un diámetro de 4.5 cm aproximadamente. Hay algunas calcificaciones de ubicación central por disección ya conocida. Arteria pulmonar de calibre normal. Corazón de tamaño normal, derrame pericárdico laminar. No observo adenopatías mediastínicas. En la pared torácica derecha se observa una protésis vascular que tiene una colección líquida periprotésica. Colelitiasis.
IMPRESIÓN: Colección líquida en torno a protésis vascular de pared torácica derecha. Enfisema pulmonar severo. Voluminosa hernia hiatal. Ateromatosis aortocoronaria. Disección aórtica tipo B crónica. Colelitiasis.